Tomografía computada de tórax

Hallazgos:
Árbol tráqueo bronquial principal permeable. Pulmones adecuadamente insuflados con opacidades de tipo cicatricial en ambos ápices pulmonares mayor a derecha. Opacidad nodular irregular de 5 mm en el lóbulo superior derecho (imagen 89). No se observan nódulos sospechosos. Áreas de enfisema centrolobulillar y paraseptal de predominio en ápices pulmonares, mayor a derecha. Superficies pleurales y pericardio sin alteraciones. Corazón de tamaño normal. Grandes vasos mediastínicos de calibre y trayecto conservado. Arco aórtico y aorta descendente con placas marginales de ateroma calcificado. No se observan linfonodos mediastínicos aumentados de tamaño. Dilatación esofágica. Esqueleto torácico. Fenómenos columna dorsal con cambios degenerativos, con áreas hiperdensas en los cuerpos de las vértebras T5, T7 y T12, compatible con material de relleno.

Impresión:
Enfisema pulmonar. Opacidades en ambos ápices pulmonares de aspecto cicatricial. Opacidad nodular superior derecha, inespecífica. Se sugiere controlar. Ateromatosis aórtica.